Informe de TC de tórax

Hallazgos:
Tráquea y bronquios permeables, de calibre conservado. Parénquima pulmonar de estructura normal, sin focos de condensación. Los pequeños nódulos pulmonares visualizados en estudio previo no presentan cambios de morfología ni tamaño. No han aparecido otros nódulos. Superficies pleurales normales, sin derrame. Grandes vasos de trayecto y calibre conservado. Arterio-esclerosis aórtica y de arterias coronarias. Corazón sin cambios. Linfonodos hiliares y mediastínicos sin alteraciones.

Impresión:
Pequeños nódulos pulmonares sin cambios al comparar con estudio anterior.